Tomografía computada de tórax
Hallazgos: Plano adiposo retroesternal conservado, no observo contacto de estructuras vasculares ni camaras cardiacas con el esternon. Árbol tráqueo-bronquial principal permeable. Dilatación del tronco de la arteria pulmonar, mide 3.3 cm a nivel de su raiz. Moderadas calcificaciones parietales aórticas en el arco. Corazón aumentado de tamaño a expensas de la aurícula izquierda. Pericardio fino, sin calcificación, con leve derrame. Calcificaciones en válvula aórtica y anillo mitral. Pulmones bien insuflados, sin sombras de condensación. escasos engrosamientos septales lisos. Cuatro nódulos de 2 mm en lóbulo superior derecho, algunos calcificados, Cinco nódulos de hasta 3mm en lóbulo inferior derecho. Dos nódulos de 4mm y 4 de 2mm en lóbulo inferior izquierdo. Dos nódulos de 2 mm en lóbulo superior izquierdo. Calcificación hiliar derecha de 4mm No se observa derrame pleural. No se observa linfonodos mediastínicos aumentados de tamaño. En cortes abdominales superiores se observa cálculos vesiculares. Se observa además lesión focal hepática hipodensa de 16mm
Impresión: Cardiomegalia con dilatacion de auricular izquierda. Dilatación de arteria pulmonar. Valvulopatia aórtica y mitral. Pequeños nódulos pulmonares de aspecto benigno. Lesion focal hepatica que pordría corresponder a quiste hepático. Colelitiasis que se sugiere estudiar dirigidamente.